Tomografía computada de tórax

Descripción de hallazgos:
Vía aérea central permeable. Significativa disminución del vidrio esmerilado difuso y engrosamiento septal liso bilateral. Reexpansión casi completa de atelectasias del lóbulo inferior derecho y del lóbulo medio, actualmente persisten bandas atelectásicas subsegmentarias bibasales. Significativa disminución del derrame pleural derecho, actualmente laminar. No se observaba realce patológico de sus hojas ni engrosamientos nodulares. Cardiomegalia global, de predominio izquierdo. Calcificaciones coronarias. Adelgazamiento miocárdico del VI con un pequeño trombo intracavitario apical, de menor tamaño respecto estudio contrastado de septiembre de 2018 Actualmente mide 11 x 4 mm (previo 20 x 12 mm). Discreto derrame pericárdico, de menor cuantía. Leve dilatación de la aorta ascendente y del tronco de la arteria pulmonar, sin cambios. Ateromatosis aórtica y supra aórtica. No se observan adenopatías mediastínicas. Linfonodo retrocrural derecho prominente de 8 mm. Resto sin cambios significativos que consignar.

Impresión diagnóstica:
Significativa disminución de los signos de congestión intersticial y del derrame pleural derecho, actualmente laminar. Reexpansión casi completa de las atelectasias del lóbulo inferior derecho y lóbulo medio. Secuelas de infarto con pequeño trombo intracavitario apical de menor tamaño respecto estudio contrastado de septiembre de 2018. Resto sin cambios significativos consignar.